Informe de TC de tórax
Hallazgos: Arteria pulmonar adecuadamente contrastada, de calibre normal. No se observan defectos de llene sugerentes de tromboembolismo pulmonar. Aorta de trayecto y calibre normal. Árbol tráqueo-bronquial principal permeable. Corazón de tamaño normal, relación VD/VI menor de 1 No se observa linfonodos mediastínicos aumentados de tamaño. Atelectasias subsegmentarias bibasales. No se observa derrame pleural.
Impresión: Examen negativo para tromboembolismo pulmonar. Atelectasias subsegmentarias bibasales.